Tomografía computada de tórax
Descripción de hallazgos: Tráquea y bronquios principales permeables. Nódulo pulmonar sólido en el segmento anterior basal del lóbulo inferior derecho que mide 7 mm. y en estudio previo medía 3 mm. Bandas atelectásicas en ambos lóbulos inferiores, segmento lateral del lóbulo medio. No observo focos de consolidación de parénquima pulmonar. En el mediastino no se observa adenopatías, estómago ascendido sin evidente engrosamiento parietal, hay una hernia a través del aspecto lateral izquierdo al hiato, que contiene asas de delgado y colon. Fusión de arcos costales a izquierda. Linfonodo para-cardíaco derecho, de 8 mm. Reservorio de quimioterapia superior izquierdo con extremo distal de catéter en vena cava superior. Ateromatosis cálcica de arterias coronarias acentuada.
Impresión diagnóstica: Nódulo pulmonar del lóbulo inferior derecha que ha aumentado de tamaño respecto a estudio previo. Adenopatía paracardíaca derecha. Hernia a través del hiato esofágico, que contiene colon y asas de intestino delgado, determina atelectasia pasiva del pulmón adyacente.